INFORME DE TC DE TÓRAX

HALLAZGOS:
Moderada cantidad de gas en el mediastino en sus segmentos anterior, medio y posterior, incluyendo el pericardio. Leve a moderado enfisema intersticial pulmonar bilateral de predominio central y de las partes blandas de la regiones cervical, torácica anterior y supraclaviculares, mayor a derecha. Árbol traqueo-bronquial principal permeable. No se observan soluciones de continuidad evidentes de la vía aérea central. No se observa imágenes de condensación. No se observa derrame pleural ni neumotórax. Grandes vasos mediastínicos de calibre normal. Como variante anatómica se observa arteria subclavia derecha aberrante. Corazón de tamaño normal. Esófago no distendido. Linfonodos mediastínicos de tamaño normal.

IMPRESIÓN:
Moderado neumomediastino, asociado a enfisema intersticial y de partes blandas de la región cervical, torácica y supraclavicular.